TC de tórax

Hallazgos:
Artefacto por movimiento respiratorio y adquisición en espiración. Vía aérea principal permeable. No se observa focos de condensación ni nódulos pulmonares sospechosos. No se observa derrame pleural. Grandes vasos mediastínicos permeables y de calibre conservado. Fina imagen lineal hiperdensa en posición de ductus arterioso, sin demostrarse flujo en esta exploración, probablemente corresponda al ligamento arterioso. Catéter central derecho con extremo distal en vena cava superior. Corazón de tamaño normal, sin derrame pericárdico. No se observa adenopatías mediastínicas, hiliares ni axilares. Fracturas costales bilaterales múltiples, sin desplazamiento significativo, en distintas etapas de consolidación.

Impresión:
Fracturas costales bilaterales.